INFORME DE TC DE TÓRAX
HALLAZGOS: Tráquea y bronquios principales permeables, de calibre normal. Pulmones sin condensación, derrame pleural ni neumotórax. Nódulo pulmonar sólido de 3 mm en el segmento anterior del lóbulo superior izquierdo (imagen 130). No se observa linfonodos mediastínicos mayores de 10 mm. Adenopatías axilares izquierdas de hasta 18 mm. Corazón de tamaño normal. Sin derrame pericárdico. Grandes vasos mediastínicos de trayecto y calibre normal. Esqueleto torácico sin lesiones infiltrativas ni traumáticas evidentes.
IMPRESIÓN DIAGNÓSTICA: Pequeño nódulo pulmonar del lóbulo superior izquierdo de naturaleza indeterminada. Adenopatías axilares izquierdas.